Tomografía computada de tórax
Descripción de hallazgos: Examen técnicamente adecuado, con buena opacificación de la arteria pulmonar y sus ramas. No se observan defectos de llene en el árbol arterial pulmonar compatibles con trombos. Tronco de la arteria pulmonar de 27 mm de diámetro. Cámaras cardiacas de tamaño conservado, con relación VD/VI < 1. Grandes vasos mediastínicos sin alteraciones. No se observan linfonodos mediastínicos aumentados de tamaño. Superficies pleurales y pericardio sin alteraciones. Árbol traqueo-bronquial principal permeable. Pulmones hipoinsuflados. Opacidades en vidrio esmerilado hacia el aspecto posterior de ambos campos pulmonares. No se observan imágenes de condensación ni nódulos sospechosos. Incidentalmente se observa contenido denso en la vesícula biliar, que podría corresponder a colelitiasis, Neumoperitoneo, enfisema de partes blandas en relación a la musculatura paraespinal y escasa cantidad de gas en el espacio epidural, en contexto postquirúrgico. Esqueleto torácico sin lesiones traumáticas ni infiltrativas evidentes.
Impresión: Examen sin evidencias de tromboembolismo pulmonar. Opacidades en vidrio esmerilado en el aspecto posterior de ambos campos pulmonares, probablemente en el contexto de hipoinsuflación. Contenido denso en vesícula biliar que podría corresponder a colelitiasis.